TOMOGRAFÍA COMPUTADA DE TÓRAX

DESCRIPCIÓN DE HALLAZGOS:
Tráquea y bronquios permeables y de calibre normal. Parénquima pulmonar de estructura conservada. Opacidades lineales basales posteriores de aspecto hipo ventilatorio. No se observan nódulos pulmonares. Superficies pleurales normales. La aorta ascendente mide 31 mm y la descendente 22 mm. El tronco en la arteria pulmonar principal mide 23 mm. Corazón de tamaño normal. Linfonodos hiliares y mediastínicos sin alteración.

IMPRESIÓN:
Examen sin evidencias de diseminación secundaria intra torácica.